Informe de TC de tórax
Hallazgos: Examen técnicamente adecuado, con buena opacificación de la arteria pulmonar y sus ramas. No se observan defectos de llene en el árbol arterial pulmonar compatibles con trombos. Tronco de la arteria pulmonar de 26 mm de diámetro. Cámaras cardiacas de tamaño conservado, con relación VD/VI < 1. Grandes vasos mediastínicos sin alteraciones. No se observan linfonodos mediastínicos aumentados de tamaño. Superficies pleurales y pericardio sin alteraciones. Árbol traqueo-bronquial principal permeable. Persiste nódulo de 2 mm en la pared posterior de la tráquea y algunas bronquiectasias bilaterales, sin cambios. Persiste nódulo de 4 mm en el lóbulo inferior izquierdo periférico. Áreas de vidrio esmerilado nodulares de distribución en parche en lingula y lóbulo superior derecho. Foco de condensación periférico en segmento anterio del lóbulo superior izquierdo. Puente óseo que une el octavo y noveno arcos costales derechos. Reservorio de quimioterapia en el lado derecho de la pared torácica, con catéter en vena cava superior. Imagen quística renal izquierda de 13 mm.
Impresión diagnóstica: Examen sin evidencias de tromboembolismo pulmonar. Foco de condensación en lóbulo superior izquierdo y áreas de vidrio esmerilado bilaterales, posiblemente de origen inflamatorio - infeccioso. Resto del examen sin variaciones significativas respecto a estudio previo.